TOMOGRAFÍA COMPUTADA DE TÓRAX

HALLAZGOS:
Árbol traqueo-bronquial principal permeable. No se observan imágenes de condensación ni nódulos sospechosos. Persiste la impactación mucosa en língula. Atelectasia subsegmentaria y banda cicatricial en lóbulo medio, sin cambios. Superficies pleurales y pericardio sin alteraciones. Corazón de tamaño normal. Grandes vasos mediastínicos de calibre y trayectos normales. Ha aumentado de tamaño un ganglio axilar izquierdo, actualmente mide 14 mm. Lesión osteolítica en plataforma inferior de T9, de bordes escleróticos y lesión esclerótica del cuerpo vertebral de L1, persisten sin cambios. Pequeña lesión esclerótica en el arco anterior de la cuarta costilla izquierda, sin cambios. Reservorio de quimioterapia pectoral derecho, con extremo distal de catéter en vena cava superior.

IMPRESIÓN:
Lesión osteolítica vertebral de T9 y esclerótica de L1,sin cambios. Adenopatía axilar izquierda inespecífica.